TC de tórax

Descripción de hallazgos:
Árbol traqueo-bronquial principal permeable. Enfisema centrolobulillar. Pequeño foco de condensación lingular inferior. Se observa dos nódulos sólidos de 4 mm en el lóbulo medio (im 97, 112). Derrame pleural bilateral moderado bilateral, con atelectasia pasiva de lóbulos inferiores. Corazón de tamaño normal. Calcificaciones coronarias. Leve derrame pericárdico. No se aprecia neumomediastino. El esófago, de paredes bien definidas en su tercio superior, presenta edema parietal en su tercio distal, de márgenes mal definidos, donde además se encuentra rodeado contenido hipodenso, con una colección que lo rodea, mejor visualizada en el estudio de abdomen. No se observa adenopatías mediastínicas. Linfonodo paraesofágico superior derecho, de hasta 9 mm de diámetro menor. Aorta y arteria pulmonar de calibre normal. Placas parietales calcificadas en aorta y vasos supra-aorticos. Esqueleto torácico sin lesiones traumáticas ni infiltrativas evidentes.

Impresión:
Colección líquida mediastínica periesofágica del tercio inferior. Moderado derrame pleural bilateral, con atelectasia pasiva de lóbulos inferiores. Pequeño foco de condensación lingular inferior. Leve derrame pericárdico. Pequeños nódulos pulmonares derechos, de naturaleza indeterminada. Ateromatosis aorto-coronaria y de vasos supra-aorticos.